Tomografía computada de tórax

Descripción de hallazgos:
Árbol traqueo-bronquial principal permeable. Ha disminuido la densidad y levemente la extensión de las opacidades pulmonares bilaterales, las cuales presentan similar distribución que en el estudio anterior. Actualmente se observa en vidrio esmerilado asociado a retículo intralobulillar, y algunas de dilataciones bronquiales basales. No han aparecido otros focos de condensación. Nódulo pulmonar izquierdo de 6 mm en el lóbulo inferior, inespecífico (imagen 263), que no estaba presente en el estudio de septiembre. Nódulo calcificado en el lóbulo superior izquierdo. Se ha resuelto el derrame pleural bilateral. Corazón de tamaño normal. Dilatación del tronco de la arteria pulmonar, mide 32 mm. Ateromatosis cálcica del arco aórtico. Linfonodos mediastínicos levemente aumentados de tamaño, sin variación significativa. Esqueleto torácico sin lesiones destructivas. Artrosis glenohumeral derecha y calcificaciones periarticulares glenohumerales bilaterales. Masa renal derecha. Colecistolitiasis.

Impresión diagnóstica:
Disminución del compromiso pulmonar al comparar con estudio previo. Resolución del derrame pleural bilateral. Pequeño nódulo pulmonar izquierdo inespecífico. Leve dilatación del tronco de la arteria pulmonar. Ateromatosis aórtica.